TOMOGRAFÍA COMPUTADA DE TÓRAX
HALLAZGOS: Árbol traqueo bronquial principal permeable. Grandes vasos mediastínicos de calibre y trayecto normales. Aorta con calcificaciones parietales. Pulmones adecuadamente insuflados sin imágenes de condensación. Nódulos pulmonares sin cambios respecto a exámenes previos. No se observa derrame pleural ni neumotórax. No se observa linfonodos mediastínicos aumentados de tamaño. Corazón de tamaño normal. No se observa derrame pericárdico.
IMPRESIÓN DIAGNÓSTICA: Pequeño nódulos pulmonares de aspecto benigno (sin cambios respecto a examenes previos desde el año 2006).